TC de tórax
Descripción de hallazgos: Grandes vasos mediastínicos de trayecto y calibre normal. Pulmones bien insuflados, zonas de enfisema centrolobulillar principalmente en lóbulos medio y superiores. Zonas retículares intralobulillares periféricas, en algunas zonas asociadas a atenuación en vidrio esmerilado y bronquiolectasias por tracción. No se observa derrame pleural. Masa de adenopatías confluentes subcarinales, de aproximadamente 6 cm de diámetro mayor, con extensión hacia los hilios y peribronquiales en el lobulo inferior derecho. El bronquio intermedio y bronquio lobar inferior derecho se observa estenosado y el bronquio del lobulo medio amputado. Adenopatías mediastínicas paratraqueales derechas, prevasculares, paraesofágicas superiores, y cervicales a derecha, con diámetros que alcanzan hasta los 3,3 cm. Corazón de tamaño normal, derrame pericárdico leve. Engrosamiento de ambas glandulas SSRR, de aspecto nodular a izquierda.
Impresión: Las alteraciones descritas son compatibles con neo pulmonar derecho central con adenopatías mediastínicas. Parece menos probable un proceso linfoproliferativo. Las alteraciones de las glandulas SSRR y el derrame pericárdico pueden corresponder compromiso metastático. Enfisema pulmonar combinado con zonas de fibrosis cortical.